INFORME DE TC DE TÓRAX
HALLAZGOS: Examen técnicamente adecuado con opacificación óptima de la arteria pulmonar y sus ramas. En comparación con respecto a examen previo han desaparecido la mayoría de los trombos intra luminales. Persiste defectos lineales no oclusivos en ramas segmentarias del lóbulo inferior y superior derechos, y LII. No se demostró ramas estenóticas. Corazón de tamaño normal, con adecuada relación VD / VI (menor a 1). Pericardio fino. La arteria pulmonar mide 26 mm y la aorta ascendente mide 30 mm. No se observa linfonodos mediastínicos aumentados de tamaño. Árbol tráqueo bronquial principal permeable. No se observan imágenes de condensación. No se observa derrame pleural ni neumotórax. No se observa nódulos pulmonares de aspecto sospechoso. Pleura fina. Esqueleto óseo torácico sin lesiones.
IMPRESIÓN: Control de embolía pulmonar, defectos residuales lineales no oclusivos según lo descrito.